TC de tórax

Antecedentes:
Trauma de alta dirigida. Obs fractura costal. Obs fractura de hombro izquierdo.

Hallazgos:
Vía aérea principal permeable. No se observan imágenes de condensación ni nódulos. Sospechosos. No se observa derrame pleural. Aorta y arteria pulmonar principal de calibres conservados. Escasas placas ateromatosas aórticas calcificadas. Vasos supraaórticos de calibre y trayecto conservados. Corazón de tamaño conservado. no se observa derrame pericárdico. Ateromatosis cálcica coronaria. No se identifican adenopatías mediastínicas ni hiliares. Esqueleto torácico sin evidencia de fractura de aspecto agudo. Porciones visibles del abdomen sin alteraciones.

Impresión:
Examen sin hallazgos de significado patológico.